Informe de TC de tórax
Descripción de hallazgos: Tráquea y bronquios principales permeables. Pequeño traqueocele posterolateral derecho. No se observa focos de consolidación. Pequeño nódulo pulmonar calcificado en segmento basal posterior del LID (imagen 203), benigno, sin cambios con respecto a estudio previo. No se observa nódulos mayores de 4 mm. Superficie pleural y pericardica sin alteraciones. Grandes vasos mediastínicos de calibre normal. Placas de ateroma hipodensas aórticas. Calcificaciones en troncos supraaórticos. Corazón de tamaño normal. No se observa linfonodos aumentados de tamaño. Cambios degenerativos en columna dorsal. Esqueleto torácico sin evidencias de lesiones traumáticas o infiltrativas. Lesión de densidad adiposa en el espesor del musculo trapecio derecho, de 22 mm. Pequeña hernia diafragmática posterior derecha con contenido adiposo Nódulo hipodenso en el lóbulo tiroideo derecho de 10 mm.
Impresión: Sin evidencia de diseminación torácica. Nódulo de estirpe lipomatosa del trapecio derecho, posiblemente lipoma. Pequeño nódulo tiroideo derecho. Ateromatosis aórtica.